TC de tórax
Descripción de hallazgos: Árbol traqueobronquial principal permeable. Tres nódulos sólidos de hasta 4 mm en el segmento basal posterior del LID (imágenes 270, 226 y 223). No se observan imágenes de condensación. Superficies pleurales y pericardio sin alteraciones. No se observan linfonodos mediastínicos aumentados de tamaño. Grandes vasos mediastínicos de calibre y trayecto normales. Corazón de tamaño normal. No se observan lesiones óseas traumáticas o destructivas en el esqueleto toráxico.
Impresión: Pequeños nódulos pulmonares derechos de naturaleza indeterminada.